Informe de TC de tórax

Hallazgos:
Tráquea y bronquios principales permeables. No se observan focos de condensación ni nódulos pulmonares mayores a 3 mm. Superficies pleurales parietal y diafragmática sin alteraciones. Bandas atelectásicas bibasales subsegmentarias. Corazón de tamaño normal. Pericardio sin derrame. Grandes vasos mediastínicos de calibre conservado. Adenopatías paratraqueal inferior derecha de 13 mm y perihiliares derechas con tenue calcificación difusa. Adenopatía subcarinal izquierda de 20 mm. Linfonodos tenuamente calcificados hiliares bilaterales. No se observan lesiones óseas traumáticas ni destructivas en esqueleto torácico. Múltiples lesiones hepáticas con densidad líquida, algunas con fina calcificación de su pared y otras de mayor tamaño que improntan el contorno hepático, no caracterizables completamente en este estudio no contrastado. Disminución de la densidad hepática de aspecto geográfico, que puede estar en contexto de esteatosis hepática.

Impresión:
Adenopatías mediastínicas, algunas con tenue calcificación difusa. Lesiones hepáticas hipodensas, posiblemente quísticas.